Tomografía computada de tórax

Hallazgos:
Árbol traqueo-bronquial principal permeable. Bula subpleural apical derecha de 22 mm. No se observan focos de condensación ni nódulos sospechosos. Superficies pleurales y pericardio sin alteraciones. Corazón de tamaño normal. Grandes vasos mediastínicos de trayecto y calibre normales. Ateromatosis calcificada y no calcificado del arco aórtico y aorta descendente, así como del origen de la arteria subclavia izquierda. No se observan linfonodos mediastínicos aumentados de tamaño. Esqueleto torácico sin lesiones de aspecto agresivo. La línea pequeño nódulo hipodenso tiroideo izquierdo.

Impresión:
Ateromatosis aórtica. Pequeño nódulo tiroideo izquierdo.